Hallazgos:
Árbol tráqueo-bronquial principal permeable. Pulmones adecuadamente insuflados, sin imágenes de condensación. Finas bandas atelectásicas en el segmento anterior del LSD y língula. Opacidades nodulares en el lóbulo inferior izquierdo de distribución peribronquial, de hasta 10 mm. de diámetro Superficies pleurales y pericardio sin alteraciones. No se observa derrame pleural ni neumotórax. Corazón de tamaño normal. Grandes vasos mediastínicos de trayecto y calibre normales. La aorta ascendente mide 27 mm y el tronco de la arteria pulmonar 24 mm. No se observan linfonodos mediastínicos aumentados de tamaño. Esqueleto torácico sin lesiones.

Impresión:
Opacidades en vidrio esmerilado basal izquierdo de posible etiología inflamatoria. Se sugiere controlar.